DESCRIPCIÓN DE HALLAZGOS: Examen técnicamente adecuado, con buena opacificación de la arteria pulmonar y sus ramas. No se observan defectos de llene en el árbol arterial pulmonar compatibles con trombos. Tronco de la arteria pulmonar de 28 mm de diámetro. Cámaras cardiacas de tamaño conservado, con relación VD/VI < 1. Grandes vasos mediastínicos sin alteraciones. Ateromatosis calcificada de aorta, troncos supraaórticos y arterias coronarias. En examen actual se observan algunas linfoadenopatías mediastínicas, las de mayor tamaño paratraqueales derechas y subcarinales de hasta 11mm. Linfoadenopatías hiliares bilaterales de hasta 12 mm , actualmente de mayor tamaño. Linfonodos calcificados para-aórticos. Superficies pleurales y pericardio sin alteraciones significativas. Árbol traqueo-bronquial principal permeable. Persiste el moderado engrosamiento bronquial difuso, más acentuado en LII. Moderado enfisema centrolobulillar y paraseptal, de predominio en lóbulos superiores, sin cambios significativos. Pulmones poco insuflados. Extensa opacidad en vidrio esmerilado difuso con algunas áreas de menor atenuación, configurando un patrón de mosaico. Pequeños focos de condensación, algunos de aspecto nodular, predominantemente en el LII y no presentes en estudio previo. Nódulos pulmonares calcificados en LSI. Esqueleto torácico sin lesiones traumáticas ni infiltrativas evidentes.
IMPRESIÓN: Examen sin evidencias de tromboembolismo pulmonar. Han aparecido opacidades nodulares y pequeños focos de condensación predominantemente el LII, de aspecto inflamatorio. Linfoadenopatías mediastínicas e hiliares bilaterales, con mayor probabilidad reactivas. Moderado enfisema pulmonar. Ateromatosis aortica y de vasos coronarios.